TC de tórax
Hallazgos: Árbol traqueo-bronquial principal permeable. No se observa imágenes de condensación. Pequeño nódulo pulmonar subsólido de 3 mm en segmento superior del lóbulo inferior izquierdo (imagen 175, serie 1), sin cambios. Dos nódulos de base pleural de 15 y 27 mm (imágenes 235 y 195, serie 2), ubicados en los segmentos basal lateral y basal posterior del lóbulo inferior derecho, uno de ellos de leve mayor tamaño (previo 12 mm). La opacidad nodular del segmento lateral del lóbulo medio de 19 mm y su nódulo adyacente de similar tamaño (imagen 190, serie 2). Atelectasia y cambios cicatriciales del lóbulo medio. Superficie pericárdica sin alteraciones. Corazón de tamaño normal. Leve derrame pleural derecho de similar magnitud. Grandes vasos mediastínicos de calibre y trayecto normales. Como variante anatómica, el tronco arterial braquiocefálico derecho da origen a la arteria carótida común izquierda. Adenopatía hiliar derecha de 19 mm (previamente 20 mm). No se observa adenopatías mediastínicas. Esqueleto torácico sin lesiones destructivas. Reservorio de quimioterapia en la región superior del hemitórax izquierdo, con catéter cuyo extremo distal se ubica en vena braquiocefálica izquierda.
Impresión diagnóstica: Nódulos pleuropulmonares derechos y adenopatía hiliar derecha compatibles con implantes secundarios, uno de ellos de leve mayor tamaño.